Informe de TC de tórax

Hallazgos:
Árbol traqueobronquial principal permeable. Parénquima pulmonar adecuadamente insuflado, sin imágenes de condensación, ni nódulos sospechosos. Las superficies pleurales, y el pericardio no muestran alteraciones. La tiroides se observa aumentada de tamaño, en forma global. Corazón y vasos mediastínicos de calibre conservado. No se demostró linfoadenopatías hiliares ni mediastínicas.

Impresión:
Sin evidencia de diseminación torácica. Bocio difuso.